Informe de TC de tórax
Hallazgos: El examen muestra una disección en la aorta descendente, con trombosis parcial del falso lumen hacia proximal y extensión distal a la aorta abdominal infrarrenal y arteria ilíaca común derecha, terminando en la arteria ilíaca externa derecha, sin compromiso de la arteria ilíaca interna ipsilateral. Presenta un punto de reentrada a nivel del origen de la arteria renal derecha. Vasos supraaórticos permeables y de calibre normal. La arteria carótida común izquierda presenta su origen en la arteria innominada (tronco bovino), como variante anatómica. Cámaras cardiacas de tamaño conservado, con relación VD/VI < 1. Tronco de la arteria pulmonar de 31 mm de diámetro. No se observan defectos de llene en el árbol arterial pulmonar compatibles con trombos. Tronco celíaco, arteria mesentérica superior y arteria mesentérica inferior permeables, sin áreas de estenosis y permeables. El origen de la arteria mesentérica inferior emerge del lumen falso. Arterias renales permeables, de calibre conservado, sin áreas de estenosis. La arteria renal derecha tiene su origen en el lumen falso y la izquierda en el lumen verdadero. Las arterias ilíaca común izquierda, ilíacas internas e ilíaca externa izquierda permeables y de calibre conservado. No se observan formaciones aneurismáticas ni signos de sangrado activo. Eje porto-espleno-mesentérico y venas hepáticas permeables. Vena cava inferior y venas ilíacas comunes, ilíacas internas e ilíacas externas permeables, de calibre y trayecto normales. Pequeñas calcificaciones parietales aortoilíacas y en el origen del tronco celíaco, arteria mesentérica superior y arterias renales, sin estenosis significativa, Pequeñas calcificaciones en el plano valvular aórtico. Incidentalmente se aprecia esteatosis hepática difusa, colelitiasis, quistes renales bilaterales de aspecto simple, diverticulosis cólica sin signos de complicación, hernias inguinales bilaterales y una hernia umbilical con contenido adiposo por donde se insinúa un asa de intestino delgado, no complicadas.
Impresión: Disección aortica Stanford II, con un punto de reentrada a nivel de la arteria renal derecha, y con compromiso del origen de la arteria renal derecha y arteria mesentérica superior. Dilatación del tronco de la arteria pulmonar. Leve ateromatosis cálcica aortoilíaca y de ramas viscerales, según lo descrito. Esteatosis hepática difusa. Colelitiasis. Quistes renales bilaterales Bosniak I. Diverticulosis cólica sin signos de complicación. Hernias inguinales bilaterales. Hernia umbilical, no complicada. NOTA: se conversa con paciente y familiar directo (hijo). Se deriva a servicio de urgencia.